Informe de TC de tórax
Hallazgos: Vía aérea principal permeable. Han aumentado de tamaño los nódulos sólidos del segmento ápico posterior y anterior del LSI, actualmente miden 14mm y 10mm respectivamente (imagen 141 y133), y previamente medían 10 y 6mm. Bronquiectasias por tracción, retículo intralobulillar y engrosamiento septal basal de similar cuantía. Ha disminuido casi por completo las opacidades en vidrio esmerilado, visto en examen previo. No se observa derrame pleural ni pericárdico. Corazón de tamaño normal. Marcapasos en región pectoral izquierda, con electrodos en aurícula y ventrículo derechos. Grandes vasos mediastínicos de trayecto y calibre normal. El tronco de la arteria pulmonar mide hasta 28 mm. Ateromatosis cálcica del arco aórtico y arterias coronarias. No se observa adenopatías mediastínicas. Nódulos tiroideos hipodensos izquierdos, sin cambios Esqueleto torácico, sin lesiones óseas traumáticas ni destructivas. Reservorio de quimioterapia en el plano subcutáneo pectoral derecho, con extremo distal en la VCS.
Impresión: Aumento de tamaño de nódulos pulmonares izquierdos, lo que sugiere progresión de la enfermedad. Enfermedad pulmonar intersticial fibrosante, con disminución significativa del vidrio esmerilado difuso bilateral. Nódulos tiroideos izquierdos, sin cambios. Ateromatosis aorto-coronaria.